TOMOGRAFÍA COMPUTADA DE TÓRAX
HALLAZGOS: Traquea y bronquios principales permeables. Moderado enfisema centrolobulillar bilateral, más acentuado en los lóbulos superiores. Bandas parenquimatosas de aspecto atelectásico bibasales. Derrame pleural laminar bilateral. Corazón de tamaño normal. Pericardio sin alteraciones. Aorta torácica descendente a derecha. Resto de los grandes vasos mediastínicos de trayecto habitual. El tronco de la arteria pulmonar se observa aumentado de calibre, mide 34 mm. Linfonodos axilares bilaterales aumentados de tamaño, miden hasta 13 mm. No se visualizan lesiones óseas destructivas. Edema generalizado.
IMPRESIÓN DIAGNÓSTICA: Enfisema pulmonar. Derrame pleural laminar bilateral. Edema generalizado. Signos de hipertensión pulmonar. Adenopatias axilares bilaterales. Aorta descendente a derecha, variante anatómica.